INFORME DE TC DE TÓRAX
DESCRIPCIÓN DE HALLAZGOS: Persiste derrame pleural loculado bilateral, mayor a izquierda, con burbujas de gas en su espesor, las burbujas han disminuido de tamaño y extensión. Han aparecido focos de condensación en los segmentos posterior del lóbulo superior derecho, lateral del lóbulo medio y en gran parte del lóbulo inferior derecho. También han aparecido algunas densidades nodulares centrolobulillares en el lóbulo superior derecho. No se observa neumomediastino. Se ha retirado el drenaje pleural izquierdo y el drenaje anterior derecho. Drenaje pleural derecho con extremo distal posterior y superior y drenaje abdominal adyacente al cardias. Burbujas de gas en relación a trayecto de tubo pleural izquierdo. Gastrostomía bien posicionada. Corazón y vasos del mediastino sin cambios. Adenopatías mediastínicas, de similar tamaño. Catéter central derecho con extremo distal en vena cava superior. Sin lesiones óseas destructivas. Pequeña costilla cervical izquierda. Resto sin cambios.